Tomografía computada de tórax
Hallazgos: Examen técnicamente adecuado, con buena opacificación de la arteria pulmonar y sus ramas. No se observan defectos de llene en el árbol arterial pulmonar compatibles con trombos. Tronco de la arteria pulmonar de 29 mm de diámetro. Cámaras cardiacas de tamaño conservado, con relación VD/VI < 1. Ateromatosis cálcica aórtica. Resto de los grandes vasos mediastínicos sin alteraciones. No se observan linfonodos mediastínicos aumentados de tamaño. Derrame pleural bilateral de moderada cuantía con contenido de baja densidad, asociado a atelectasias pasivas bilaterales. Pericardio sin alteraciones. Engrosamiento del intersticio axial y septos interlobulillares bilaterales, asociado a discreto patrón en vidrio esmerilado difuso, sugerentes de edema pulmonar. Imagen quística del segmento lateral del LII de 6 mm. Árbol traqueo-bronquial principal permeable. Pulmones hipoinsuflados, No se observan nódulos pulmonares mayores de 4 mm. Esqueleto torácico sin lesiones traumáticas ni infiltrativas evidentes. Lesión de densidad adiposa fusiforme de la pared torácica posterior derecha, bajo el plano del músculo dorsal ancho, de 66 x 27 x 92 mm, con escasos septos hiperdensos, sin nódulos evidentes en su interior y sin áreas de realce significativo. Se visualiza parcialmente un defecto de la pared abdominal posterior izquierda visible en los últimos cortes que presenta herniación de contenido aéreo y partes blandas, no caracterizable en este examen. Adelgazamiento y aumento de densidad de las partes blandas del aspecto anterior de la pared del hemitórax izquierdo.
Impresión: Examen sin evidencias de tromboembolismo pulmonar. Derrame pleural bilateral moderado asociado a atelectasias pasivas. Signos tomográficos de edema pulmonar intersticial. Lesión de estirpe lipomatosa de la pared torácica posterior derecha. Adelgazamiento y aumento de densidad de las partes blandas del aspecto anterior de la pared del hemitórax izquierdo. ¿Postquirúrgico? Correlacionar con antecedentes.